Hallazgos:
Árbol tráqueo-bronquial principal permeable. Engrosamiento difuso de las paredes bronquiales y secreciones en el lumen de la tráquea y bronquio fuente derecho. Grandes vasos mediastínicos de trayecto y calibre normal, placas parietales en cayado aórtico, aorta descendente y arteria subclavia izquierda. Enfisema paraseptal bilateral, mayor en lóbulos superiores, asociado a bula de 14 mm en segmento apicoposterior del LSI. Bandas atelectásicas bibasales, mayor a derecha y lingulares inferiores. Nódulo sólido periférico ubicado en el segmento apical del LSD, de aproximadamente 22,5 mm en su eje mayor, de borde irregular, contactando a pleura parietal, con realce heterogéneo. Dos nódulos de similares características en el mismo lóbulo, de 7 y 13 mm, este último peribroncovascular (img 39 y 47 de fase contrastada). Nódulo sólido subpleural, con realce heterogéneo, localizado en segmento apical del LSD (img 27 fase portal), de aproximadamente 10 mm. Algunos nódulos pulmonares bilaterales de hasta 5 mm, en número mayor a seis. Derrame pleural laminar derecho. Linfonodos mediastínicos de hasta 10 mm paratraqueal inferior derecho. Linfonodos hiliares derechos de hasta 13 mm, con realce heterogéneo. Corazón de tamaño normal. Lesión hipodensa de 18 mm en aspecto posterior del cuerpo vertebral T10.

Impresión diagnóstica:
Nódulo sólido pulmonar derecho de aspecto sospechoso. Nódulos pulmonares bilaterales de naturaleza indeterminada, pudieran ser de origen secundario. Adenopatías hiliares derechas. Derrame pleural laminar derecho. Enfisema pulmonar. Lesión focal vertebral dorsal que puede ser de origen secundario.